TC de tórax

Descripción de hallazgos:
Árbol traqueo-bronquial principal permeable. Pulmones sin imágenes de condensación. Pequeño nódulo en vidrio esmerilado de 3 mm en el segmento posterior del LSD (imagen 115). Otros pequeños nódulos sólidos de 3 mm en el LSI y subpleural en el LID (imágenes 103 y 220). Opacidades en vidrio esmerilado peribronquiales en el segmento anterior del LSD. Superficies pleurales y pericardio sin alteraciones. Corazón de tamaño normal. Grandes vasos mediastínicos de trayecto y calibre normales. Algunas placas calcificadas aórticas. No se observa linfonodos mediastínicos ni hiliares aumentados de tamaño. Esqueleto torácico sin lesiones destructivas ni infiltrativas evidentes.

Impresión diagnóstica:
Pequeños nódulos pulmonares bilaterales, inespecíficos. Tenues opacidades en vidrio esmerilado peribronquiales derechas inespecíficas, posiblemente inflamatorias. Ateromatosis aórtica.